Hallazgos:
Arbol traqueo bronquial proncipal permeable. Enfisema centrolobulillar y paraseptal difuso, moderado. Nódulo pulmonar de 4 mm en el lóbulo superior derecho, nódulo paracisural de 4.5 mm en el lóbulo superior izquierdo. No se observan focos de condensación. Superficies pleurales y pericardio sin alteraciones. Corazón de tamaño normal. Grandes vasos mediastinicos de trayecto y calibre normal. Ateromatosis aórtica. No se observan linfonodos hiliares aumentados de tamaño. Linfonodo paratraqueal superior derecha levemente aumentado de tamaño, mide 8 mm. Esqueleto toracico sin lesiones traumaticas ni destructivas evidentes. Cambios degenerativos en la columna dorsal.

Impresión:
Enfisema pulmonar. Nódulos pulmonares de naturaleza indeterminada. Linfonodo paratraqueal derecho levemente aumentado de tamaño.